Informe de TC de tórax

Descripción de hallazgos:
Válvula aórtica: tricúspide, con engrosamiento y calcificación de los velos. Medición del anillo valvular aórtico: Diámetro: 29 x 23,5 Área: 532 mm² Perímetro: 84,7 mm Distancia anillo -coronaria derecha: 19 mm Distancia anillo -coronaria izquierda: 9 mm Ángulo para mejor proyección de trabajo: Oblicua anterior izquierda 9°, caudal 9°. Arterias coronarias: CD: Vaso dominante, de buen calibre y desarrollo, presenta placa cálcica excéntrica proximal que no provoca estenosis. Tronco izquierdo: Largo, sin placa ni estenosis. Arteria DA: De buen calibre y desarrollo, presenta placa de predominio calcificada proximal que provoca estenosis severa. Arteria circunfleja: De mediano calibre, sin lesiones obstructivas. Senos: 32 x 30 x 31 mm Unión sino tubular: 31 aorta ascendente (a 4 cm del anillo): 38 mm Arco aórtico: calcificación mínima. Aorta descendente torácica diámetro: 28,3 mm Aorta abdominal diámetro mínimo: 17 mm Aneurisma de aorta abdominal: Ausente Accesos iliofemorales: Diámetro mínimo a derecha: 8,7 mm en segmento iliaco externo. Diámetro mínimo a izquierda: 8,1 mm en segmento iliaco externo. Tortuosidad a derecha: Moderada. Tortuosidad a izquierda: Moderada. Calcificación a derecha: Mínima. Calcificación a izquierda: Ausente Otros hallazgos: Colecistolitiasis. Quistes renales de hasta 14 mm y quiste hepático de 23 mm.

Impresión:
Escasa altura del plano del anillo valvular aórtico al origen del tronco coronario izquierdo. Accesos vasculares iliofemorales de amplitud suficiente. Enfermedad ateromatosa coronaria, lesión significativa en el segmento proximal de la DA. CAD-RADS 4A